TC de tórax

Antecedentes:
Síndrome consuntivo, disfagia de un año de evolución, endoscopia digestiva alta sin hallazgos.

Hallazgos:
Vía aérea principal permeable. No se observa focos de condensación. Opacidad nodular focal en el segmento apical del lóbulo superior derecho, de aproximadamente 16 mm. Engrosamiento septal y opacidades reticulares periféricas de predominio basal, asociadas a bronquiectasias y bronquiolectasias por tracción y tenue vidrio esmerilado. No se observa panalización. No se identifica derrame pleural. Grandes vasos mediastínicos de calibre normal, con placas de ateroma calcificadas aórticas y en el origen de los troncos supraaórticos. Corazón de tamaño conservado. No se observa derrame pericárdico. Linfonodos mediastínicos de tamaño normal. No se identifica lesiones óseas destructivas.

Impresión:
Enfermedad pulmonar difusa con fibrosis, con patrón de posible UIP. Opacidad pulmonar focal apical derecha de naturaleza indeterminada. Se sugiere controlar. Ateromatosis aórtica.